TC de tórax
Hallazgos: Tráquea y bronquios principales permeables y de calibre conservado. Enfisema pulmonar centrolobulillar y paraseptal visibles en las regiones superiores de ambos pulmones. Opacidades lineales de aspecto cicatricial en el lóbulo superior derecho asociado a dilatación bronquial. No se observan nódulos pulmonares, focos de condensación ni signos de enfermedad intersticial. Superficies pleurales normales. Grandes vasos de configuración y calibre conservado. Ateromatosis aórtica y de arterias coronarias. Corazón de tamaño normal. No se observan linfonodos hiliares o mediastínicos aumentados de tamaño. Gastrectomía total.
Impresión: Enfisema pulmonar. Examen sin hallazgos sugerentes de diseminación secundaria intratorácica.